Tomografía computada de tórax

Hallazgos:
Árbol traqueo bronquial principal permeable. Pulmones sin imágenes de condensación ni nódulos sospechosos. Bandas atelectásicas subsegmentarias en el lóbulo superior derecho. Áreas de retículo subpleural en ambos lóbulos inferiores asociado a bronquielectasias por tracción, sin cambios. No se observa panal. Mínimo enfisema paraseptal bilateral, sin cambios. Quistes aéreos de hasta 14 mm en el segmento superior del lóbulo inferior derecho, sin cambios. Superficies pleurales y pericardio sin alteraciones. Corazón de tamaño normal. Grandes vasos mediastínicos de trayecto y calibre normales. Placa calcificada en el origen de la arteria subclavia derecha. No se identifican linfonodos mediastínicos aumentados de tamaño. Anastomosis esófago enteral término lateral, sin alteraciones evidentes. Tenues nódulos tiroideos, de hasta 19 mm Esqueleto torácico sin lesiones traumáticas ni infiltrativas evidentes. Espondilosis dorsal multisegmentaria.

Impresión diagnóstica:
Examen sin evidencias de diseminación intratorácica de primario conocido. Nódulos tiroideos. Resto del estudio, sin cambios significativos.